Hallazgos: Árbol traqueo-bronquial principal permeable. Leve dilatación bronquial cilíndrica en los lóbulos inferiores. Pulmones adecuadamente insuflados, sin imágenes de condensación ni nódulos. Fino retículo y vidrio esmerilado subpleural en aspecto más anteroinferior de LM y língula, estable. Trazas de enfisema centroacinar. Superficies pleurales y pericardio sin alteraciones. Corazón de tamaño normal. Grandes vasos mediastínicos de trayecto y calibre normales. Ateromatosis cálcica de troncos supraaórticos, arco aórtico y aorta descendente. Leve dilatación de arterias bronquiales. Aumento de tamaño de las adenopatías en la cadena mamaria interna izquierda, la mayor de 11 mm (previamente 8 mm, imagen 101, serie 2). Adenopatías paracardíacas derechas, estables en tamaño hasta 6 mm. Reservorio de quimioterapia subcutáneo en región pectoral derecha con extremo distal del catéter en vena cava superior. Nódulo tiroideo derecho hipodenso de 20 mm con pequeñas calcificaciones, sin cambios. Pequeño nódulo hipodenso tiroideo izquierdo. No se observa lesiones óseas traumáticas ni infiltrativas evidentes en el esqueleto torácico.
Impresión: Aumento de tamaño de las adenopatías en la cadena mamaria interna izquierda. Mínimo enfisema centroacinar. Ateromatosis aórtica y de troncos supraaórticos. Nódulos tiroideos.